TC de tórax

Hallazgos:
Árbol traqueo-bronquial principal permeable. Pulmones adecuadamente insuflados, sin imágenes de condensación ni nódulos. Mínimo enfisema paraseptal apical bilateral Superficies pleurales y pericardio sin alteraciones. Corazón de tamaño normal. El tronco de la arteria pulmonar mide 23mm. Leve dilatación de aorta ascendente; mide hasta 41mm y presenta algunas placas calcificadas marginales. No se observan linfonodos mediastínicos aumentados de tamaño. Esqueleto torácico sin lesiones.

Impresión diagnóstica:
Mínimo enfisema pulmonar. Ateromatosis y leve dilatación de aorta ascendente.